INFORME DE TC DE TÓRAX
HALLAZGOS: Tráquea, vía aérea central permeables. Respecto a tomografía previa persiste una alteración difusa del parénquima pulmonar caracterizada por opacidad reticular fina, intra lobulillar, asociada a bronquiolectasias por tracción, y escaso vidrio esmerilado, sin panal, las alteraciones se distribuyen en la región cortical de ambos campos pulmonares, con predominio basal. Respecto a examen previo no hay variaciones significativas. Aorta, arteria pulmonar de calibre normales. Corazón de tamaño conservado. Fina calcificación en el plano de la válvula aórtica. Aorta ascendente de 30 mm. No hay derrames pleural, ni pericárdico. Las imágenes de abdomen superior muestran disminución difusa de la densidad del hígado.
IMPRESIÓN: Enfermedad pulmonar difusa fibrosa, que no muestra variaciones significativas al comparar con estudio previo. No se demostró focos de relleno alveolar. Esteatosis hepática difusa. Incipiente esclerosis de la válvula aórtica.